Hallazgos: Aumento de tamaño de las adenopatías mediastínicas. Dos adenopatías paratraqueales izquierdas que en control previo median 6 y 5 mm de diámetro, actualmente miden 13 y 12 mm de diámetro respectivamente. Adenopatía paratraqueal superior izquierda que media 12 mm de diámetro, actualmente mide 20 mm de diámetro. Adenopatía paratraqueal superior izquierda que media 2.2 cm , actualmente mide 2.7 cm . Adenopatía por delante de la arteria subclavia izquierda que medía 14 mm, actualmente mide 22 mm. Nódulo de 5 mm de diámetro en el segmento apico posterior del lóbulo superior izquierdo, sin cambios con respecto a TAC previo. El nódulo en vidrio esmerilado que se veia en este mismo segmento prácticamente ha desaparecido. Árbol traqueo bronquial principal permeable. Estructuras mediastínicas sin alteraciones. Cámaras cardiacas de tamaño normal. No se observa derrame pleural. Catéter de quimioterapia en vena cava superior.
Impresión: Aumento de tamaño de adenopatías mediastínicas. Nódulo pulmonar subcentimetrico estable en tamaño.